Informe de TC de tórax
Hallazgos: Árbol traqueo-bronquial principal permeable. Pulmones parcialmente insuflados. Se observan areas parcheadas en vidrio esmerilado difusas bilaterales de predominio perihiliar. Pequeños nódulos basales derechos de hasta 5 mm, indeterminados. . Bronquiectasis en el lóbulo superior derecho. Enfisema pulmonar centrolobulillar y paraseptal. Leve derrame pleural bilateral. Leve derrame pericárdico. Corazón de tamaño normal. Dilatación del tronco de la arteria pulmonar, mide 35 mm. Ateromatosis calcificada aortica. Ateromatosis calcificada coronaria. No se observan linfonodos mediastínicos aumentados de tamaño. Esqueleto torácico sin lesiones.
Impresión diagnóstica: Areas parcheadas en vidrio esmerialdo que pueden estar en el contexto de hemorragia alveolar. Considerar además, patología inflamatoria-infecciosa. Bronquiectasis del lóbulo superior derecho. Enfisema pulmonar. Leve derrame pleural bilateral. Leve derrame pericárdico. Dilatación del tronco de la arteria pulmonar, sugerente de hipertension pulmonar. Ateromatosis calcificada aortica y coronaria.